Informe de TC de tórax
Hallazgos: Árbol traqueo-bronquial principal permeable. Pulmones sin imágenes de condensación. Han aumentado en tamaño y cantidad los nódulos bilaterales, con distribución al azar, a modo de ejemplo un nódulo del segmento basal posterior del lóbulo inferior derecho, mide 20 mm (medía 14, imagen 230), y un nódulo del segmento superior del lóbulo inferior derecho subpleural de 20 mm (medía 10 mm, imagen128). Persisten los cambios fibróticos focales periosteofíticos en el lóbulo inferior derecho. Bandas parenquimatosas bilaterales de aspecto residual. No se observa derrame pleural ni pericárdico. Corazón de tamaño normal. Grandes vasos mediastínicos de trayecto y calibre normal. Placas ateromatosas calcificadas aorticas, vasos supraaórticos y coronarias. Adenopatías mediastínicas de hasta 13 mm que no estaba presentes en estudio anterior. Pequeña hernia hiatal por deslizamiento. No se observa lesiones óseas destructivas. Secuelas de fracturas costales derechas. Cambios degenerativos multisegmentarios.
Impresión: Control de Ca tiroideo, asociado a múltiples nódulos pulmonares compatibles con implantes secundarios, de mayor tamaño y cantidad que en estudio previo. Adenopatías mediastínicas que no estaban presentes en estudio anterior.